Hallazgos: Vía aérea principal permeable. No se observa focos de condensación. Persisten los dos nódulos pulmonares izquierdos de 3 mm (imágenes 48 y 58), sin cambios. No han aparecido nuevos nódulos. No se observa derrame pleural. Grandes vasos mediastínicos permeables y de calibre normal. Corazón de tamaño normal. Linfonodos mediastínicos normales. Pequeñas hernias diafragmáticas posteriores bilaterales, con contenido adiposo. Esqueleto torácico sin lesiones destructivas.
Impresión diagnóstica: Pequeños nódulos pulmonares izquierdos sin variaciones.